Tomografía computada de tórax

Descripción de hallazgos:
Árbol tráqueo-bronquial principal permeable. Grandes vasos mediastínicos de trayecto y calibre normal. Pequeña placa en arco aórtico y arteria subclavia derecha. Pulmones bien insuflados, sin imágenes de condensación ni nódulos. No se observa derrame pleural. No se observa linfonodos mediastínicos aumentados de tamaño. Corazón de tamaño normal. Espondilosis dorsal. Tiroides aumentada de tamaño, con múltiples nódulos bilaterales hasta 18 mm.

Impresión diagnóstica:
Examen sin hallazgos sugerentes de neumonía por COVID. Bocio multinodular.